Tomografía computada de tórax

Hallazgos:
Se obtuvo una adecuada representación del territorio arterial pulmonar mediante una inyección de medio de contraste y adquisiciones en fase de arteria pulmonar y tardía. El tronco de la arteria pulmonar se encuentra dilatado hasta 3 cm., se observa un defecto periférico de llene a nivel de la bifurcación de la rama izquierda, que se continúa con una imagen lineal hacia la arteria interlobar, también se observa un engrosamiento parietal asimétrico de la rama basal posterior para el lóbulo inferior izquierdo, no se observa otros defectos de llene. Las ramas segmentarias de la arteria pulmonar son moderadamente tortuosas al igual que las venas pulmonares. En el parénquima pulmonar se advierte atenuación en mosaico, con extensas áreas de menor atenuación comprometiendo el segmento anterior del lóbulo superior izquierdo, lóbulo medio y la mayor parte del lóbulo inferior derecho. Derrame pleural izquierdo de leve cuantía sin realce significativo en las hojas pleurales. La aorta es de calibre conservado, exhibiendo placas ateromatosas calcificadas a nivel del cayado, es moderadamente tortuosa. Corazón presenta un aumento global de tamaño, defectos de llene del medio de contraste sugerentes de trombos a nivel de la orejuela derecha, existiendo dos imágenes, de aproximadamente 1.3 y 2 cm., la orejuela auricular izquierda donde se aprecia una imagen en su base de aproximadamente 1 cm., y la aurícula izquierda adosada a la porción más craneal del septo inter-auricular, de aproximadamente 1.6 cm. Calcificaciones en las arterias coronarias. No observo engrosamiento ni calcificaciones del pericardio, leve derrame pericárdico en receso periaórtico sin realce significativo de las hojas pericárdicas. Esófago torácico de características normales. En forma incidental en los cortes que incluyen abdomen se advierte un aneurisma parcialmente trombosado de 1.2 cm. de la arteria esplénica. Tiroides de aspecto multinodular, parcialmente intratorácica.

Impresión diagnóstica:
Hallazgos compatibles con hipertensión pulmonar de origen trombo-embólico, demostrándose material organizado adosado a la pared de la arteria pulmonar izquierda a nivel de su bifurcación, y otros pequeños defectos de llene más periféricos. Trombos intracavitarios en ambas aurículas. Leve derrame pleural izquierdo. Pequeño aneurisma de la arteria esplénica. Bocio multinodular parcialmente intratorácico.